TOMOGRAFÍA COMPUTADA DE TÓRAX
HALLAZGOS: Árbol traqueo bronquial principal permeable, con secreciones en su interior. No se observan imágenes de condensación. Remisión parcial de la lesión nodular del LSD, descrito en examen previo y tenue aumento de tamaño de nódulo sólido en el segmento apico posterior del LSI, que actualmente mide 4 mm de tenue mayor densidad (imagen 11). Persisten opacidades nodulares en vidrio esmerilado del segmento anterior del LSD, segmento lateral del LM y segmento basal posterior del LID, compatibles con impactación mucosa, sin variaciones significativas. Opacidades focales en vidrio esmerilado en LID, sin cambios. No se observa derrame pleural. Pericardio sin alteraciones. Corazón de tamaño normal. Grandes vasos mediastínicos de calibre y trayecto conservado. Calcificaciones parietales aórticas y troncos supra aórticos. Linfonodos hiliares y mediastínicos sin cambios. Adenopatía cervical inferior izquierda de 13 mm, también sin variaciones. Esqueleto torácico sin lesiones destructivas. Tiroides de tamaño normal. Lesión focal hepática en el LD de 23 mm.
IMPRESIÓN: Enfermedad de la vía aérea pequeña, caracterizada por impactación mucosa, de similares características que el examen anterior. Pequeño nódulo apical izquierdo de leve mayor tamaño y densidad que en el examen previo. Adenopatía cervical inferior izquierda. Opacidades en vidrio esmerilado del LID, sin cambios significativos. Lesión focal hepática